DESCRIPCIÓN DE HALLAZGOS:
Examen técnicamente adecuado, con buena opacificación de la arteria pulmonar y sus ramas. Defecto de llene periférico de la arteria pulmonar izquierda y segmentaria para el lóbulo superior izquierdo. Otros defectos de llene lineales en la rama interbolar, lobar y segmentarias del lóbulo inferior derecho. Tronco de la arteria pulmonar mide 30 mm. Cámaras cardíacas de tamaño conservado, con relación al VD - VI menor a 1. Grandes vasos mediastínicos de trayecto y calibre conservados. Superficies pleurales y pericardio sin alteraciones. Árbol traqueo-bronquial principal. No se observan focos de condensación. Nódulo ovalado de 6 mm en segmento anterior del lóbulo superior derecho (imagen 129). Atelectasias bibasales. Esqueleto torácico sin lesiones traumáticas ni destructivas.

IMPRESIÓN:
Signos de tromboembolismo pulmonar bilateral de aspecto no reciente, sin signos de sobrecarga derecha. Nódulo pulmonar derecho de naturaleza indeterminada.